Tomografía computada de tórax
Hallazgos: Masa sólida centrada en el hilio izquierdo, lobulada, mal definida en su borde mediastínico que se encuentra a nivel de la carina, de aproximadamente 86 mm x 59 mm x 63 mm de diámetros transverso, ántero-posterior y longitudinal respectivamente, que realza en forma heterogénea con el medio de contraste y que se extiende hacia el segmento apical del LSI por su borde mediastínico asociada a retracción del parénquima pulmonar adyacente. Ejerce efecto de masa sobre la arteria pulmonar izquierda, disminuyendo significativamente su calibre observando un paso filiforme del medio de contraste a través de la masa y sobre la vena pulmonar superior izquierda, no visualizada. Además se observa obliteración de los bronquios del LSI y disminución del diámetro del bronquio principal izquierdo y del segmento lingular. Numerosos nódulos sólidos pulmonares bilaterales. Los de mayor tamaño miden 12 mm y se ubican en el segmento anterior del LID y en el segmento anterior del LSI. Tenues opacidades de vidrio esmerilado en regiones posteriores del LSI. Superficies pleurales sin alteraciones. Leve derrame pericárdico. Corazón de tamaño normal. Aorta, vasos supra-aórticos, venas pulmonares derecha e inferior izquierda permeables y de trayecto habitual. El tronco de la arteria pulmonar mide 29 mm de diámetro. Pequeñas placas de ateroma calcificadas del arco aórtico. Adenopatías mediastínicas e hiliares bilaterales, subcarinales, para-aórtica, paratraqueales y supraclavicular izquierda. Esqueleto torácico sin lesiones traumáticas ni infiltrativas evidentes.
Impresión: Masa pulmonar sólida de aspecto neoplásico centrada en el hilio izquierdo que contacta la carina y que ejerce significativo efecto de masa sobre los bronquios adyacentes y sobre la arteria pulmonar izquierda y vena pulmonar superior ipsilateral. Numerosos nódulos pulmonares bilaterales y adenopatías mediastínicas y cervicales. Algunas áreas de vidrio esmerilado en la región posterior del LSI que pueden ser de origen inflamatorio-infeccioso, correlacionar con antecedentes clínicos. Ateromatosis aórtica.